Tomografía computada de tórax
Hallazgos: Disminución de volumen en las regiones superiores de ambos pulmones, asociado a bronquiectasias, más destacado en el pulmón izquierdo. Engrosamiento bronquial bilateral. No se observan nódulos pulmonares ni focos de condensación. Superficies pleurales normales. Grandes vasos de configuración y calibre conservado. Placas de ateroma calcificadas en aorta y arterias coronarias. Linfonodos mediastínicos normales. Corazón de tamaño normal. No se observan linfonodos cervicales inferiores o axilares aumentados de tamaño.
Impresión diagnóstica: Cambios cicatriciales en las regiones superiores de ambos pulmones asociado a bronquiectasias. Ateroresclerosis aórtica y de arterias coronarias.